Hallazgos:
Arbol tráqueo bronquial principal permeable. No se observan imágenes de condensación, derrame pleural ni neumotórax. Nódulo poligonal de 4 mm en segmento medial del lóbulo medio. Nódulos pulmonares de 4 mm en segmento anterior del lóbulo superior izquierdo (imagen 48), de 3 mm (2) en segmento basal anteromedial del lóbulo inferior izquierdo (imagen 74 y 82) y de 4 mm en segmento basal lateral del lóbulo inferior izquierdo (imagen 87). No se observa linfonodos mediastínicos aumentados de tamaño. Grandes vasos mediastínicos de calibre normal, la aorta ascendente mide 30 mm y el tronco de arteria pulmonar 25 mm. Corazón de tamaño normal. No se observa derrame pericárdico. Esqueleto óseo torácico sin lesiones significativas. Pequeño nódulo hipodenso tiroideo derecho de 3 mm.

Impresión diagnóstica:
Pequeños nódulos pulmonares bilaterales de naturaleza indeterminada.